HALLAZGOS: Vía aérea principal permeable, con algunas secreciones en el lumen de la tráquea y vía aérea periférica. No se observa focos de condensación. Dos nódulos en vidrio esmerilado de 5 mm en el segmento basal anteromedial del lóbulo inferior izquierdo (imágenes 114 y 115). Leve enfisema paraseptal y centrolobulillar bilateral, de predominio en lóbulos superiores. Algunas densidades en vidrio esmerilado periféricas, que impresionan en relación con hábito tabáquico. No se observa derrame pleural. Grandes vasos del mediastino de calibre normal, con calcificaciones parietales aórticas y en vasos supraaórticos. Algunas calcificaciones aórticas comprometen la región sinusal y la aorta ascendente tubular. Corazón de tamaño normal. Extensas calcificaciones en arterias coronarias. No se observa derrame pericárdico. No se observa adenopatías mediastínicas ni axilares. Esqueleto torácico sin lesiones destructivas. Pequeño nódulo suprarrenal derecho de 8 mm con densidad de tejido adiposo.
IMPRESIÓN: Nódulos subsólidos en lóbulo inferior izquierdo de naturaleza indeterminada. Se sugiere controlar en 3 meses. Enfisema pulmonar. Ateromatosis aortocoronaria. Pequeño nódulo suprarrenal derecho con caracteres de adenoma.